Tomografía computada de tórax
Descripción de hallazgos: Árbol traqueo-bronquial principal permeable, con divertículos traqueales subcarinales sin cambios. Pulmones sin imágenes de condensación. Nódulo de 4 mm en el segmento superior del LID (imagen 103), sin variaciones. No se observa otros nódulos. Superficies pleurales y pericárdica sin alteraciones. Corazón de tamaño normal. Grandes vasos mediastínicos de calibre y trayecto normales. No se observa linfonodos mediastínicos aumentados de tamaño. Esqueleto torácico sin lesiones destructivas ni infiltrativas evidentes. Reservorio de quimioterapia pectoral derecho, con catéter cuyo extremo distal se ubica en vena cava superior.
Impresión diagnóstica: Pequeño nódulo pulmonar derecho, indeterminado y sin cambios.